Tomografía computada de tórax

Hallazgos:
Examen limitado por artefacto de movimiento y respiración del paciente Árbol traqueo-bronquial principal permeable. Pulmones adecuadamente insuflados, con una foco de condensación de los segmentos basales del lóbulo inferior izquierdo, marginado por un halo en vidrio esmerilado. Además se observa otro foco a nivel del segmento lateral del lóbulo medio. No se observa derrame pleural ni neumotórax. Superficies pleurales y pericardio sin alteraciones. Corazón aumentado de tamaño, con gran dilatación de la aurícula izquierda. Se observa válvula protésica en anillo mitral. Dispositivo marcapasos bicameral. Grandes vasos mediastínicos de trayecto normal. La aorta ascendente mide 39 mm y el tronco de la arteria pulmonar 44 mm. Adenopatías mediastínicas paratraqueales y subaórticas de hasta 11 mm. Esqueleto torácico sin lesiones traumáticas ni infiltrativas evidentes. Alambres de esternotomía contínuos.

Impresión:
Focos de condensación basal derecho y de lóbulo medio, marginado por vidrio esmerilado, lo que pudiera estar en contexto de una hemorragia alveolar. Signos de hipertensión pulmonar, caracterizados por aumento de tamaño de la arteria pulmonar. Cardiomegalia, con dilatación de la aurícula izquierda. Adenopatías mediastínicas.